TC de tórax

Hallazgos:
Árbol tráqueo-bronquial principal permeable. En pared de traquea se observa leve engrosamiento de su pared que no se modifica en imágenes post tos. Grandes vasos mediastínicos de trayecto y calibre normal. Tronco de arteria pulmonar mide 23 mm. Escasas placas ateromatosas calcicas en aorta. Corazón de tamaño normal. Pulmones bien insuflados. Leve enfisema paraseptal en lóbulos superiores. Pequeña opacidad periferica, peribronquiolar de 11 mm en segmento superior de LII, en su interior se observa broncograma aereo. Nódulo calcificado de 2 mm en segmento apical de LSI, nódulos menores de 2 mm en segmento apical de LSD, uno de 3 mm en segmento lateral de lóbulo medio y opacidad nodular de 5 mm en segmento anterior de LSI. No se observa derrame pleural. No se observa linfonodos mediastínicos aumentados de tamaño.

Impresión:
Enfisema paraseptal. Pequeños nódulos pulmonares, de naturaleza indeterminada. Opacidad nodular pulmonar en LII, que puede corresponder a una lesión neoplásica. Leve engrosamiento de pared traqueal. Ateromatosis cálcica de la aorta.